Tomografía computada de tórax

Hallazgos:
Árbol traqueo bronquial principal permeable. En ambos campos pulmonares se observan múltiples nódulos sólidos de distribución al azar, de diferentes tamaños, el mayor de 18 mm en el segmento superior del lóbulo inferior izquierdo. No se observa focos de condensación. No se observa derrame pleural. Linfonodos paratraqueal inferior derecho, subcarinales e hiliares bilaterales aumentados de tamaño hasta 22 en el hilio izquierdo, con realce en anillo y centro hipodenso. Corazón de tamaño normal. Vasos mediastínicos de trayecto y calibre normales, permeables. Ateromatosis de la aorta, de sus ramas supraaórticas y de arterias coronarias. Corazón de tamaño normal. Superficie pericárdica sin alteraciones. Esqueleto torácico sin lesiones destructivas.

Impresión:
Múltiples nódulos pulmonares bilaterales y adenopatías hiliares y mediastínicas, compatibles con implantes secundarios. Ateromatosis aortocoronaria.